Hallazgos: En el territorio vascular pulmonar todos los vasos explorados tienen calibre normal, sin defectos de llene que sugieran tormboembolismo. El tronco de la arteria pulmonar mide 2.4 cm y la relación ventrículo derecho-ventrículo izquierdo es menor de 1. No se observa derrame pericárdico. Tubo traqueal bien situado. Derrame pleural bilateral, asociado a condensación atelectásica en segmentos posteriores de ambos lóbulos inferiores. En ambos lóbulos inferiores y en el lóbulo medio se identifican opacidades de relleno alveolar y en vidrio esmerilado de distribución centrolobulillar que pueden estar dado por un compromiso inflamatorio-infeccioso o un sangramiento pulmonar. Tubo traqueal bien situado.
Impresión: Examen sin hallazgos sugerentes de tromboembolismo pulmonar. Leve derrame pleural bilateral. Las opacidades visible en el parénquima pueden ser secundario a un compromiso inflamatorio o bien sangramiento pulmonar.